Tomografía computada de tórax

Hallazgos:
Corazón aumentado de tamaño. Leve derrame pericárdico. Derrame pleural bilateral mayor a derecha asociado a condensación en lóbulo inferior y bandas atelectásicas en el lóbulo medio. Leve condensación subpleural basal posterior izquierda y bandas atelectásicas en la língula. Prótesis valvulares. No se observan colecciones mediastínicas. Suturas metálicas esternales continuas.

Impresión diagnóstica:
Derrame pleural bilateral asociado a condensación y bandas atelectásicas. Derrame pericárdico. Corazón aumentado de tamaño.